INFORME DE TC DE TÓRAX
DESCRIPCIÓN DE HALLAZGOS: Se observa pequeñas formaciones quísticas aisladas (aproximadamente 8), la mayor de ellas de aproximadamente 13 mm de diámetro en el segmento apicoposterior del lóbulo superior izquierdo. No se observa focos de condensación. Escasas densidades reticulares intralobulillares en la cortical de ambos lóbulos inferiores, de carácter inespecífico. El árbol traqueobronquial principal se observa permeable. Las estructuras vasculares mediastínicas no presentan alteraciones. No se observa linfonodos mediastínicos aumentados de tamaño. No se observa derrame pleural. No se observa derrame pericárdico.
IMPRESIÓN: Pequeñas formaciones quísticas pulmonares, posiblemente como manifestación de compromiso pulmonar por su patología de base (Síndrome de Sjogren).